Informe de TC de tórax
Antecedentes: Obs masa mediastínica.
Hallazgos: Vía aérea permeable. No se observan focos de condensación o nódulos mayores de 5 mm. Banda atelectásicas subsegmentarias inferiores bilaterales. No se observa derrame pleural. Arco aórtico a derecha con arteria subclavia izquierda aberrante. Los diámetros de la aorta son normales. Arteria pulmonar de calibre conservado. Corazón de tamaño normal. Linfonodos hiliares y mediastínicos sin alteraciones. Linfonodos cervicales inferiores axilares normales. Estructura ósea sin lesiones destructivas o infiltrativas.
Impresión diagnóstica: Arco aórtico a derecha.